Informe de TC de tórax
Hallazgos: Tráquea y bronquios principales permeables. Bandas atelectásicas bibasales. Opacidades reticulares y en vidrio esmerilado en la región medial de ambos lóbulos inferiores, a izquierda con imagen de ocupación del espacio aéreo, retracción y dilatación bronquial, que impresionan estar en contexto actínico post radio-terapia. No se observan nódulos mayores de 4 mm. Grandes vasos mediastínicos de trayecto y calibre conservados. No se observan linfonodos mediastínicos aumentados de tamaño. Corazón de tamaño normal. Placas de ateroma calcificadas en arterias coronarias. Esófago dilatado, con ascenso gástrico en la región postero-lateral derecha de la cavidad torácica. Superficies pleural y pericárdica sin alteraciones. No se identifica derrame pleural ni neumotórax. Esqueleto torácico sin evidencias de lesiones traumáticas ni infiltrativas. Reservorio de quimioterapia en hemitórax izquierdo con extremo del catéter a nivel del tronco braquiocefálico izquierdo.
Impresión diagnóstica: Opacidades en vidrio esmerilado y focos de ocupación del espacio aéreo en el LII, compatible con neumonitis actínica. Cambios post quirúrgicos con ascenso gástrico a la cavidad torácica, sin signos de complicación.